Tomografía computada de tórax

Antecedentes:
Carcinomatosis de peritoneal. Búsqueda de primario.

Hallazgos:
Tráquea y bronquios permeables. Leve derrame pleural bilateral mayor en el lado izquierdo. Atelectasias basales posteriores en relación al derrame y banda parenquimatosas atelectásicas subsegmentarias o cicatriciales. No se observan nódulos o masas pulmonares. Aorta torácica y arteria pulmonar de calibre conservado. Algunas placas de calcio en la pared aórtica y arterias coronarias. Corazón con aumento de tamaño de la aurícula. Linfonodos mediastínicos e hiliares de tamaño normal. Estructura ósea sin lesiones.

Impresión diagnóstica:
Examen sin hallazgos sugerentes de enfermedad neoplásica en el tórax. Leve derrame pleural bilateral y atelectasias basales.